TOMOGRAFÍA COMPUTADA DE TÓRAX
HALLAZGOS: Árbol traqueo-bronquial principal permeable. Pulmones adecuadamente insuflados, sin imágenes de condensación ni nódulos. Leve enfisema paraseptal en el segmento apicoposterior del lóbulo superior izquierdo y en el segmento apical del lóbulo superior derecho. Tenues opacidades en vidrio esmerilado en los segmentos posteriores de los lóbulos inferiores que pueden reflejar hipoinsuflación. Superficies pleurales y pericardio sin alteraciones. Corazón de tamaño normal. Grandes vasos mediastínicos de trayecto y calibre normales. Placas de ateroma parcialmente calcificadas en aorta No se observan linfonodos mediastínicos aumentados de tamaño. Adenopatía hiliar izquierda (imagen 169) y algunos linfonodos prominentes hiliares bilaterales. Esqueleto torácico sin lesiones traumáticas o destructivas evidentes. Tres focos de enostosis en la cabeza humeral derecha. Cambios degenerativos en la columna dorsolumbar.
IMPRESIÓN: Leve enfisema paraseptal bilateral. Adenopatía hiliar izquierda. Ateromatosis aórtica.